Informe de TC de tórax

Hallazgos:
Traqueostomía, bien posicionada. Vía aérea principal permeable. Se ha resuelto la condensación y atelectasia del lóbulo inferior izquierdo. Enfermedad pulmonar difusa con elementos de fibrosis, sin cambios significativos respecto a examen previo. Disminución de volumen de los lóbulos inferiores que más bien

Impresión diagnóstica:
Imágenes hiperdensas pleurales a derecha también sin cambios. No se observa derrame pleural. Aumento de calibre del tronco de la arteria pulmonar hasta 33 mm. Calcificaciones parietales de la aorta y los troncos supraaórticos. Corazón aumentado de tamaño, sin derrame pericárdico. No se observa adenopatías mediastínicas ni hiliares. Sonda enteral avanzada a estómago. Pequeños nódulos hipodensos tiroideos bilaterales. No se observa lesiones óseas destructivas.